TC DE TÓRAX

HALLAZGOS:
Se realiza adquisición helicoidal desde los ápices a las bases pulmonares, posterior a la administración del medio de contraste endovenoso. Se obtiene adecuada opacificación de arteria pulmonar y sus ramas hasta el nivel subsegmentario. No se observan defectos de llene sugerentes de tromboembolismo pulmonar. El corazón es de tamaño normal. No se observa desplazamiento de septum interventricular. Relación VD/VI es menor a 1. No se observa derrame pericárdico. No se observan adenopatías mediastínicas. Árbol traqueo bronquial principal permeable. Atelectasia que compromete el segmento basal medial y posterior del lóbulo inferior derecho y el segmento posterior del lóbulo inferior izquierdo. Derrame pleural laminar a derecha.. En los cortes altos del abdomen se observa leve cantidad de líquido libre perihepático y algunas burbujas de neumoperitoneo. Suturas metálicas quirúrgicas a nivel gástrico.

IMPRESIÓN:
Examen sin hallazgos sugerentes de tromboembolismo pulmonar agudo. Atelectasias basales bilaterales. Derrame pleural laminar derecho. Cambios post quirúrgicos de gastrectomía parcial.